TC de tórax
Hallazgos: Tráquea y bronquios principales permeables. Pulmones bien insuflados. No se observan focos de condensación pulmonar. No se observan nódulos pulmonares mayores de 5 mm. Superficie pleural y pericárdica sin alteraciones. Corazón de tamaño normal. Grandes vasos mediastínicos de calibre y trayecto habituales. No se identifican linfonodos mediastínicos e hiliares mayores de 10 mm. Nódulos de schmorl multisegmentarios y irregularidad de algunas plataformas vertebrales.
Impresión: Nódulos de schmorl compatibles con una enfermedad de Schewermann.